Informe de TC de tórax
Hallazgos: Árbol tráqueo-bronquial principal permeable. Nódulo calcificado en el segmento posterior del lóbulo superior derecho, benigno. Nódulo sólido de 3 mm en el segmento basal posterior izquierdo. No se observan focos de condensación. Superficies pleurales y pericardio sin alteraciones. Corazón de tamaño normal. Grandes vasos mediastínicos de calibre y trayecto normal. Ateromatosis aórtica y coronaria. Lesión nodular ovalada de 12 x 28 mm de ubicación prevascular en el mediastino anterior y densidad de partes blandas, sugerente de adenopatías. Esqueleto torácico sin lesiones traumáticas ni destructivas. Hernias de Bochdalek con contenido adiposo.
Impresión: Nódulo en el mediastino anterior que puede corresponder a una lesión dependiente del timo. Se sugiere controlar. Ateromatosis aórtica y coronaria.